Descripción de hallazgos: Árbol traqueo-bronquial principal permeable. Pulmones adecuadamente insuflados, sin imágenes de condensación ni nódulos. Superficies pleurales y pericardio sin alteraciones. Corazón de tamaño normal. Grandes vasos mediastínicos de trayecto y calibre normales. No se observan linfonodos mediastínicos aumentados de tamaño. Esqueleto torácico sin lesiones de aspecto agresivo. Asimetría mamaria, con mama derecha de mayor tamaño, no se identifican colecciones evidentes.
Impresión diagnóstica: TC de tórax sin hallazgos patológicos a nivel del parénquima pulmonar. Aumento de tamaño de la mama derecha que se sugiere caracterizar en forma dirigida